Hallazgos:
Árbol traqueo-bronquial principal permeable. Leve engrosamiento bronquial bilateral. Múltiples áreas de atenuación en vidrio esmerilado de distribución periférica, bilaterales asociadas a engrosamiento septal periférico y crazy paving. Superficies pleurales y pericardio sin alteraciones. Corazón de tamaño normal. Grandes vasos mediastínicos de trayecto y calibre normales. Ateromatosis aórtica. No se observan linfonodos mediastínicos aumentados de tamaño. Disminución de altura del cuerpo vertebral de T12 sugerente de fractura. De forma incidental se observan en lóbulo hepático izquierdo una lesión hipodensa de 12 mm de diámetro.

Impresión:
Hallazgos altamente sospechosos de neumonía covid 19, en el contexto clinico adecuado. Correlacionar clinicamente. Fractura del cuerpo vertebral de T12. Lesión hepática en lóbulo izquierdo, indeterminada.